Tomografía computada de tórax

Descripción de hallazgos:
Diltación del tronco de la arteria pulmonar, con 40 mm de diámetro. No se observan defectos de llene en el árbol arterial pulmonar compatibles con trombos. Artefacto de movimiento que impide la evaluación de las ramas subsegmentarias basales. Aumento de tamaño de las cámaras cardiacas derechas, con relación VD/VI > 1. Calcificación del aspecto inferior del anillo válvula mitral. Reflujo del contraste a la vena cava inferior y hepáticas. Placas parietales calcificadas en aorta, vasos supraaórticos y coronarios. No se observan linfonodos mediastínicos aumentados de tamaño. Linfonodos mediastínicos calcificados, asociado a granuloma cálcico en lóbulo superior derecho. Superficies pleurales y pericardio sin alteraciones. Árbol traqueo-bronquial principal permeable. Pulmones poco insuflados. Similares cambios fibróticos pulmonares bilaterales caracerizados por panal, bronquiectasias por tracción y retículo. Opacidades en vidrio esmerilado múltiples niveles, que han aumentado levemente respecto a estudio previo. Esqueleto torácico sin lesiones agresivas. Fracturas por aplastamiento de los cuerpos vertebrales L1 y L2.

Impresión diagnóstica:
Examen negativo para tromboembolismo pulmonar. Progresión de opacidades pulmonares respecto a estudio previo, patron consistente con neumonía viral. Enfermedad pulmonar difusa fibrosa. Signos de hipertensión pulmonar y sobrecarga derecha. Ateromatosis aortocoronaria y de vasos supraaórticos. Fracturas por aplastamiento de los cuerpos vertebrales L1 y L2.